Hallazgos:
Árbol traqueo-bronquial principal permeable, con algunas secreciones en bronquio fuente izquierdo. El pulmón izquierdo presenta una cisura accesoria en el segmento lingular, con hiperinsuflación del parénquima del lóbulo accesorio. Patrón reticular en ambos campos pulmonares, de distribución periférica y basal, asociado a bronquioloectasias por tracción y bronquiectasias por tracción, de predominio en lóbulo medio y lóbulos inferiores. Mínimo enfisema paraseptal apical bilateral. No se observan imágenes de condensación ni nódulos. Superficies pleurales sin alteraciones. Corazón de tamaño normal y pericardio sin alteraciones. Calcificaciones en arterias coronarias. Grandes vasos mediastínicos de trayecto y calibre normales. El tronco de la arteria pulmonar mide 28 mm. Ateromatosis cálcica del arco aórtico y aorta descendente. No se observan linfonodos mediastínicos aumentados de tamaño, algunos están parcialmente calcificados. Esqueleto torácico sin lesiones. Aumento de tamaño del lóbulo tiroideo derecho, con al menos dos nódulos hipodensos, el mayor de 16 mm. Clips metálicos y cambios de aspecto postquirúrgicos en riñón derecho. Dilatación de la pelvis renal ipsilateral. Imagen quística renal izquierda de 15 mm.

Impresión:
Examen sin evidencias de diseminación torácica de su patología de base. Enfermedad pulmonar difusa, con algunos signos de fibrosis, con patrón de posible UIP. Ateromatosis cálcica aortocoronaria. Bocio nodular. Mínimo enfisema pulmonar.